Informe de TC de tórax

Hallazgos:
Árbol tráqueo bronquial principal permeable. Grandes vasos mediastínicos de trayecto y calibre normal. Aorta, arteria subclavia izquierda y coronarias con calcificaciones en su pared. Pulmones bien insuflados, sin imágenes de condensación. Nódulo calcificado de bordes bien definidos de 3 mm en segmento anterior de lóbulo superior izquierdo (img 61). Opacidades reticulares asociadas a patrón en vidrio esmerilado, bibasales. Imágenes de enfisema centrolobulillar escaso. No se observa derrame pleural. No se observa linfonodos mediastínicos aumentados de tamaño. Corazón aumentado de tamaño. Esqueleto torácico sin alteraciones.

Impresión:
Cardiomegalia. Aterosclerosis aórtica y coronaria. Examen sin evidencias de adenopatías.